TC de tórax

Hallazgos:
Válvula aórtica tricúspide, con moderada calcificación de sus velos (score de calcio de 1528.9 UA). Los diámetros de la raíz aórtica son: Anillo: 22.5x 27.2 mm. Área a nivel al anillo 4,94 mm². Perímetro del anillo: 8,07 cm. Porción sinusal: 29 x 32 x 32 mm. Altura del anillo a la coronaria izquierda 16.9 mm y a la coronaria derecha 18,8 mm. En unión seno tubular mide 31,8 x 32,3 x 30,5 mm. Aorta ascendente tubular alcanza 30 x 29,9 mm. Mejor proyección de trabajo: Oblicua anterior derecha 8°, caudal 7°. En el eje ilio femoral derecho el diámetro mínimo es de 4.5 mm a nivel de la femoral común, presenta placas de ateroma parcialmente calcificadas moderadas - severas, casi concéntricas. Moderada tortuosidad en segmento ilíaco. El diámetro mínimo en el eje ilio femoral izquierdo es de 5.2 mm en segmento ilíaco externo distal, con calcificación casi concéntrica. Paredes vasculares moderada a severamente calcificadas, no concéntricas, con moderada tortuosidad en el segmento ilíaco. Existe enfermedad arterial oclusiva significativa de ambas extremidades inferiores con oclusión de segmento femoral superficial proximal bilateral. Troncos supraaórticos permeables y de calibre conservado. Placas de ateroma parcialmente calcificadas en orígenes de los troncos supraaórticos, que comprometen menos de 25% de calibre del lumen. Arterias subclavias permeables, sin segmentos estenóticos. Placas ateromatosas parcialmente calcificadas parietales en aorta ascendente, arco, descendente y abdominal, aneurisma de la aorta abdominal infra renal con un diámetro máximo de 5,4 cm, y trombosis concéntrica que ocupa aproximadamente 60% de lumen, de superficie marcadamente irregular. El nacimiento de arterias coronarias es normal, con dominancia izquierda. Ateromatosis cálcica difusa de arterias coronarias. Corazón de tamaño conservado. No se observa trombos intracavitarios. La arteria pulmonar de calibre conservado, mide 27 mm. En el territorio vascular pulmonar no se observa evidentes defectos de llene que sugieran trombos. No se observan adenopatías hiliares o mediastínicas. Tráquea y bronquios permeables, de calibre normales. No se observan imágenes de condensación. No se observa derrame pleural. Nódulo sólido de 4mm en el segmento basal anteromedial del lóbulo inferior izquierdo (imagen 188). Moderado enfisema paraseptal y centrolobulillar bilateral. Estructura ósea sin lesiones destructivas o infiltrativas. Pectus excavatum, con índice de Haller de 3,57. Pequeños nódulos hipodensos tiroideos bilaterales. Nódulo suprarrenal izquierdo, con densidad espontánea de aproximadamente 12 UH, mide 17 mm.

Impresión diagnóstica:
Ateromatosis aortocoronaria. Extensa ateromatosis aortoilíaca calcificada con accesos iilio femorales de pequeño calibre (Sitios de mayor estenosis: 5,2 mm a izquierda y 4,5 mm a derecha). Aneurisma de la aorta abdominal parcialmente trombosado. Enfermedad arterial oclusiva de las extremidades inferiores, oclusión del segmento femoral superficial bilateral. Enfisema pulmonar. Nódulo pulmonar izquierdo, de aspecto indeterminado. Nódulo suprarrenal izquierdo. Pectus excavatum.